TC de tórax
Descripción de hallazgos: Tráquea y bronquios principales permeables. Estructuras vasculares mediastínicas de trayecto y calibre normales. Ateromatosis cálcica aórtica y de vasos supraaórticos. Bandas atelectásicas en ambos lóbulos inferiores. Pequeños nódulos pulmonares bilaterales inespecíficos. Destacan tres pequeños nódulos sólidos periféricos en el lóbulo inferior derecho de 4 a 6 mm de diámetro (imagen 265) y otros 3 de 6 mm en el vértice del lóbulo superior izquierdo, uno de ellos con pequeño centro radiolúcido. Pequeños focos triangulares densos de base pleural en el lóbulo superior izquierdo. Corazón de tamaño normal. Derrame pericárdico laminar. No se observa derrame pleural.
Impresión diagnóstica: Nódulos pulmonares subcentimétricos bilaterales inespecíficos. Pequeños focos triangulares de base pleural en el LSI ¿secuelas de eventos embólicos?